TOMOGRAFÍA COMPUTADA DE TÓRAX
HALLAZGOS: Examen limitado por artefacto de movimiento respiratorio y estudio en expiración. Tráquea y bronquios fuentes permeables. Fenómenos atelectásicos en los lóbulos inferiores. Tenues opacidades en vidrio esmerilado, bilaterales, de predominio central. No se observa derrame pleural ni neumotórax. Grandes vasos mediastínicos de calibre y trayecto normales. Defectos de llene centrales en arteria pulmonar derecha, que se extienden a rama lobar superior e interlobar a derecha y ramas segmentarias y subsegmentarias compatibles con trombos. Otras imágenes similares en ramas segmentarias y subsegmentarias del pulmón izquierdo. Corazón aumentado de tamaño, con crecimiento de las cavidades derechas. No se observa derrame pericárdico. Linfonodos mediastínicos de tamaño normal. Sonda enteral con extremo infradiafragmático. Leve disminución de altura de cuerpos vertebrales dorsales medios.
IMPRESIÓN: Tromboembolismo pulmonar bilateral de aspecto agudo. Cardiomegalia, con crecimiento de cavidades derechas.